INFORME DE TC DE TÓRAX

HALLAZGOS:
Arbol traqueobronquial principal permeable. En el parénquima pulmonar se demuestran dos opacidades planas en relación a las respectivas cisuras mayores derecha e izquierda, de aproximadamente 4 mm, de aspecto benigno. No se observan áreas de condensación ni signos de compromiso pulmonar intersticial. No hay signos de derrame pleural. Aorta y la arteria pulmonar de calibre normal, placas de ateroma mixtas en el arco y la aorta descendente. Esófago torácico de características normales. Corazón de tamaño normal. No hay alteraciones pericárdicas. En forma incidental se ve un nódulo hipodenso del lóbulo tiroideo derecho, de unos 10 mm y una imagen diverticular del fondo gástrico.

IMPRESIÓN:
Examen sin evidencias de extensión intratorácica de su enfermedad de base. Opacidades planas de aspecto benigno subpleurales bilaterales. Nódulo del lóbulo tiroideo derecho, se sugiere su evaluación con ultrasonido.